TC de tórax

Hallazgos:
Examen técnicamente adecuado, con buena opacificación de la arteria pulmonar y sus ramas. No se observan defectos de llene en el árbol arterial pulmonar compatibles con trombos. Tronco de la arteria pulmonar de 27 mm mm de diámetro. Corazón de tamaño normal, con relación VD/VI < 1. Grandes vasos mediastínicos sin alteraciones. No se observan linfonodos mediastínicos aumentados de tamaño. Superficies pleurales y pericardio sin alteraciones. Árbol traqueo-bronquial principal permeable. Pulmones adecuadamente insuflados, múltiples focos en vidrio esmerilado que comprometen todo los segmentos pulmonares de distribución central y periférica, con algunas zonas de patrón en mosaico, con algunos pequeños focos de los segmentos posteriores de ambos lóbulos inferiores. No se observan nódulos pulmonares. Esqueleto torácico sin lesiones de aspecto agresivo, focos de enostosis en T2 y T11 . Nódulo sólido mamario en cuadrante inferior interno izquierdo. Hernia hiatal con ascenso del fondo gástrico.

Impresión:
Examen sin evidencias de tromboembolismo pulmonar Vidrio esmerilado difuso y algunos pequeños focos de condensación bilaterales, con patrón indeterminado para COVID. Puede corresponder a proceso inflamatorio - Infeccioso. Nódulo mamario izquierdo sugerente de lesión con Hernia hiatal.